Informe de TC de tórax
Descripción de hallazgos: Árbol traqueo-bronquial principal permeable. Escasas secreciones traqueales altas. Engrosamiento difuso de la pared traqueal y de bronquios principales de hasta 5 mm de espesor, con respecto de la pared membranosa. Alcanza un diámetro transverso de la tráquea de hasta 6 mm y se asociada disminución de calibre en el origen de los bronquios para el lóbulo superior derecho y medio, sin variaciones significativas. Calcificaciones endoluminales del bronquio subsegmentario anterior del lóbulo inferior izquierdo, sin cambios No se observan focos de condensación. Micronódulos en la superficie pleural de los lóbulos superiores y nódulos sólidos menores de 5 mm bilaterales, sin cambios significativos respecto a estudio previo. No han aparecido nuevos nódulos. Persiste el retículo subpleural en los lóbulos inferiores asociado a tenue vidrio esmerilado y calcificaciones dendriformes, de similar extensión y densidad. Ya no se observa un pequeño foco en vidrio esmerilado peribroncovascular en segmento basal posterior del lóbulo inferior izquierdo. No se ha agregado panal ni bronquiectasias por tracción. Corazón de tamaño normal. Grandes vasos mediastínicos de calibre conservado. Ateromatosis aórtica, de vasos supraaórticos y coronarias. Reservorio de quimioterapia supraclavicular derecho con extremo distal de cateter en vena cava superior. No se observan linfonodos mediastínicos aumentados de tamaño. Esqueleto torácico no se observan lesiones óseas de aspecto agresivo.
Impresión: Traqueobroncopatía osteocondroplástica sin variaciones significativas. Pequeños nódulos pulmonares bilaterales estables. Estabilidad del la enfermedad pulmonar intersticial con patrón indeterminado para UIP. Ateromatosis aortocoronaria y supraaórtica.